Descripción de hallazgos:
Se observan numerosos micromódulos en ambos pulmones de distribución al azar, la mayoría de ellos no mayores de ellos no mayores de 2 a 3 mm de diámetro. Se suma a estos algunos nódulos de mayor tamaño, de contornos irregulares, todos ellos rodeando ejes broncovasculares y uno de ellos con broncograma. Las estructuras vasculares mediastínicas no presentan alteraciones. No observo linfonodos mediastínicos aumentados de tamaño.

Impresión:
Patrón micronodular de distribución al azar. Por el tamaño no uniforme de las lesiones parece más probable un cuadro neoplásico. La ausencia de linfonodos mediastínicos no descarta la posibilidad de linfoma.